HALLAZGOS:
Examen técnicamente adecuado, con buena opacificación de la arteria pulmonar y sus ramas. No se observan defectos de llene en el árbol arterial pulmonar compatibles con trombos. Tronco de la arteria pulmonar de 24 mm de diámetro. Cámaras cardiacas de tamaño conservado, con relación VD/VI < 1. Grandes vasos mediastínicos sin alteraciones. No se observan linfonodos mediastínicos aumentados de tamaño. Superficies pleurales y pericardio sin alteraciones. Árbol traqueo-bronquial principal permeable. Pulmones adecuadamente insuflados, sin imágenes de condensación. Tenues área de retículo subpleural en ambos ápices pulmonares y en los segmentos basales posteriores de ambos lóbulos inferiores. Nódulo pulmonar sólido de 5 mm en el segmento apicoposterior del lóbulo superior izquierdo (imagen 52), inespecífico. Esqueleto torácico sin lesiones.

IMPRESIÓN:
Examen sin evidencias de tromboembolismo pulmonar. Nódulo pulmonar izquierdo, inespecífico